Hallazgos. Vía aérea principal permeable. Extensos focos de vidrio esmerilado bilaterales en todos los lóbulos pulmonares, tanto peribroncovasculares como periféricos, acompañados de engrosamiento septal dando un patrón "en empedrado" y de incipiente focos de relleno alveolar pequeños periféricos en el lóbulo inferior derecho. No se observa neumotórax ni derrame pleural. Grandes vasos mediastínicos de calibre normal. Calcificaciones parietales aórticas. Corazón de tamaño normal, no se observa derrame pericárdico. Linfonodos mediastínicos menores de 10 mm. Sin lesiones óseas de carácter agresivo. Lesión hipodensa hepática en el segmento VII, de aspecto quístico.

Impresión diagnóstica:
Neumonía multifocal con patrón altamente sugerente de Covid 19. Ateromatosis aórtica.